TC de tórax
Hallazgos: Examen técnicamente adecuado, con buena opacificación de la arteria pulmonar y sus ramas. No se observan defectos de llene en el árbol arterial pulmonar compatibles con trombos. Tronco de la arteria pulmonar de 21 mm de diámetro. Cámaras cardiacas de tamaño conservado, con relación VD/VI < 1. Grandes vasos mediastínicos de trayecto y calibre habitual. Ateromatosis parcialmente calcificada en el arco aórtico. No se observan linfonodos mediastínicos aumentados de tamaño. Superficies pleurales y pericardio sin alteraciones. Árbol traqueo-bronquial principal permeable. Dilatación bronquial en el segmento apical y posterior del LSD y en los aspectos posteriores de ambos lóbulos inferiores. Múltiples opacidades en vidrio esmerilado asociado a engrosamiento septal liso, con tenue patrón "en empedrado" de distribución predominantemente periférica, con compromiso de todos los lóbulos pulmonares. Se acompañan de pequeños focos de condensación en el segmento apical y posterior del LSD y en el segmento basal lateral del LII. Bandas parenquimatosas subpleurales en el aspecto posterior del LID. No se observan nódulos pulmonares mayores de 5 mm. Lesión ósea mixta del arco anterior de la quinta costilla derecha, levemente expansiva, con respeto de la cortical, de aspecto no agresivo. Esteatosis hepática y cuatro lesiones hipodensas hepáticas de aspecto quístico.
Impresión diagnóstica: Examen sin evidencias de tromboembolismo pulmonar. Hallazgos altamente sugerentes de neumonía por COVID 19. Ateromatosis aórtica. Lesión ósea mixta del quinto arco costal anterior derecho de aspecto no agresivo. Esteatosis hepática.